TOMOGRAFÍA COMPUTADA DE TÓRAX
HALLAZGOS: Nódulos tiroideos en istmo y lóbulo izquierdo, el mayor de ellos de 17 mm impronta la tráquea en su pared anterior. Árbol traqueo-bronquial principal permeable. Engrosamiento bronquial bilateral leve, de predominio central. Pulmones adecuadamente insuflados, sin imágenes de condensación. Numerosos nódulos centrolobulillares, más evidentes en el LII, algunos con morfología de árbol brote. Se asocian a otras opacidades nodulares de mayor tamaño, mal delimitadas de hasta 10 mm. Opacidades en vidrio esmerilado en el segmento anterior del LSI, inespecíficas. Superficies pleurales y pericardio sin alteraciones. Corazón con aumento de tamaño de las cavidades derechas. Grandes vasos mediastínicos de trayecto y calibre normales. Defecto de llene periférico en el tronco de la arteria pulmonar de contorno bien definido. No se observan linfonodos mediastínicos aumentados de tamaño. Esófago con contenido aéreo y escasas secreciones. Esqueleto torácico sin lesiones.
IMPRESIÓN DIAGNÓSTICA: Cambios inflamatorios bronquiales y signos de bronquiolitis, que puede ser secundario a aspiración o infección. Trombo crónico en el tronco de la arteria pulmonar. Cardiomegalia. Nódulos tiroideos.